Informe de TC de tórax
Hallazgos: Vía aérea principal permeable. No se observa focos de condensación. Los nódulos pulmonares que se controlan de los segmentos basal posterior del lóbulo inferior derecho y anterior del lóbulo superior izquierdo no ha variado de tamaño (hasta 5 mm). No han aparecido otros nódulos. Enfisema pulmonar aislado. No se observa derrame pleural. La vena yugular interna derecha es de pequeño calibre y hay algunas colaterales venosas en mediastino superior. Restantes vasos del mediastino permeables y de calibre conservado. Defecto de llene el central en rama arterial pulmonar para el segmento basal posterior del lóbulo inferior derecho, en este estudio no angiográfico. Corazón de tamaño normal. No se observa derrame pericárdico. Pequeña hernia hiatal por deslizamiento. No se identifica adenopatías mediastínicas. Esqueleto torácico sin lesiones infiltrativas. Reservorio subcutáneo pectoral derecho con catéter con extremo distal en aurícula derecha.
Impresión diagnóstica: Pequeños nódulos pulmonares bilaterales, estables. Tromboembolismo pulmonar segmentario basal derecho de aspecto agudo, sin signos de sobrecarga ventricular. Pequeña hernia hiatal. Signos de trombosis venosa crónica yugular interna derecha.